INFORME DE TC DE TÓRAX

ANTECEDENTES CLÍNICOS:
Sepsis de foco no precisado, endocarditis versus neumonía, insuficiencia renal aguda en diálisis.

HALLAZGOS:
Traqueal permeable, tubo traqueal a 39 mm de la carina. Engrosamiento bilateral de las paredes bronquiales. Ocupación por abundante contenido hipodenso del bronquio fuente izquierdo y del bronquio intermedio derecho. Atelectasia del lóbulo medio, lóbulo inferior derecho y del segmento apicoposterior de lóbulo superior izquierdo. Atelectasia y condensación del lóbulo inferior izquierdo. No se observa nódulos pulmonares sospechosos. Derrame pleural bilateral leve a moderado. Grandes vasos del mediastino permeables. El tronco arteria pulmonar mide 33 mm. La aorta ascendente mide 41 mm. Extensas calcificaciones parietales aórticas y de troncos supraaórticos. Corazón aumentado de tamaño, especialmente a expensas de las aurículas. No se observa trombos intracavitarios. Calcificaciones coronarias y en planos valvulares aórtico y mitral. No se observa derrame pericárdico. Linfonodos mediastínicos de tamaño normal. Catéter central derecho con extremo distal en vena cava superior. Marcapasos subcutáneo pectoral izquierdo con electrodos con extremos en aurícula y ventrículo derechos. Sonda enteral avanzada abdomen. Secuelas de fracturas costales izquierdas.

IMPRESIÓN:
Foco de condensación y atelectasia del lóbulo inferior izquierdo y atelectasias de lóbulo medio, lóbulo inferior derecho y parte del lóbulo superior izquierdo, con signos de obstrucción bronquial por secreciones. Derrame pleural bilateral. Dilatación del tronco arterial pulmonar y de la aorta ascendente. Ateromatosis aortocoronaria y de troncos supraaórticos. Cardiomegalia.